TC de tórax
Descripción de hallazgos: En el territorio vascular pulmonar no se observan defectos de llene que sugieran trombo embolismo. El tronco de la arteria pulmonar mide 2.3 cm y la relación ventrículo derecho-ventrículo izquierdo es menor de 1. La imagen sugerentes de una lesión mediastínica es dado por importante escoliosis y proyección de estructuras vasculares del hilio derecho. Moderado derrame pleural bilateral asociado a condensación atelectásicas en las regiones posteriores. No se observan nódulos pulmonares.
Impresión: Examen negativo para tromboembolismo pulmonar. Derrame pleural bilateral, asociado a condensación atelectásica bibasal.